Informe de TC de tórax

Descripción de hallazgos:
Árbol tráqueo bronquial principal permeable. Tubo traqueal con extremo distal a 2 cm de la carina. Corazón de tamaño aumentado en forma global. No observo derrame pericárdico. Aorta y ramas supra aórticas principales de calibre normal. Escasas placas de ateromas calcificados a nivel del cayado aórtico. No observo adenopatías mediastínicas. Leve derrame pleural bi basal asociado a condensación y atelectasia pasiva de los segmentos basales dependientes. Se observa además bandas atelectásicas a nivel de la língula. No se observa neumotórax. Sonda enteral con extremo distal en yeyuno. Dos vías venosas centrales con extremo distal en vena cava superior.

Impresión:
Leve derrame pleural bibasal. Condensación y disminución de segmentos basales posteriores asociado al derrame. Cardiomegalia. Ateromatosis cálcica de la aorta.